Tomografía computada de tórax
Hallazgos: Árbol traqueo-bronquial principal permeable. Pulmones adecuadamente insuflados, sin imágenes de condensación. Persisten nódulo de 2 mm en el segmento superior del lóbulo inferior derecho (Imagen 131), y otro de nódulo de 3 mm en el segmento basal lateral lóbulo inferior izquierdo (imagen 225), ambos sin cambios. No han aparecido otros nódulos. Superficies pleurales y pericardio sin alteraciones. Corazón de tamaño normal. Grandes vasos mediastínicos de trayecto y calibre normales. No se observa linfonodos mediastínicos aumentados de tamaño. Linfonodos hiliares derechos de hasta 7 mm. Leve espondilosis dorsal. No se observa lesiones traumáticas ni infiltrativas evidentes.
Impresión: Pequeños nódulos pulmonares bilaterales sin cambios.